Descripción de hallazgos: Árbol traqueo-bronquial principal permeable. Pulmones adecuadamente insuflados, sin imágenes de condensación. Estabilidad de la pequeña opacidad peribronquiolar de 3 mm en segmento superior del LII (imagen 163). No han aparecido nódulos. Leve enfisema pulmonar paraseptal. Superficies pleurales y pericardio sin alteraciones. Corazón de tamaño normal. Calcificaciones del plano valvular aórtico. Grandes vasos mediastínicos de trayecto y calibre normales. Ateromatosis mixta aórtica. No se observan linfonodos mediastínicos ni axilares aumentados de tamaño. Esqueleto torácico sin lesiones infiltrativas ni traumáticas. Cambios degenerativos de la columna dorsal. Reservorio de quimioterapia en región pectoral derecha con extremo del catéter en unión cavo-atrial. Masa con densidad adiposa intramuscular deltoidea derecha, sin cambios. Pequeños nódulos hipodensos tiroideos bilaterales, sin cambios.
Impresión: Examen sin evidencias de diseminación torácica. Resto del examen sin hallazgos nuevos.